TC DE TÓRAX

HALLAZGOS:
Vía aérea principal permeable, secreciones en el lumen de la tráquea y bronquio fuente derecho. Han aumentado de tamaño y densidad los focos de condensación y vidrio esmerilado derechos y se ha agregado extenso foco de condensación en el lóbulo inferior izquierdo. No se observa derrame pleural ni neumotórax. Corazón y vasos del mediastino sin cambios significativos. Sonda enteral con extremo distal en estómago. No han aparecido adenopatías. Resto sin variaciones significativas.